TC DE TÓRAX

HALLAZGOS:
Árbol traqueo-bronquial principal permeable. Condensación necrotizante asociada a cavitación que ocupa los segmentos apical y posterior del LSD. La condensación mide 70 x 37 mm. Cavitación de paredes gruesas e irregulares mide aproximadamente 35 x25 mm. Adyacente al bronquio para el segmento basal posterior del LII se observa condensación focal asociada a engrosamiento de la pared bronquial a ese nivel. Engrosamiento de la pared del bronquio para el segmento posterior del LII. Enfisema centrolobulillar en ambos lóbulos inferiores, algo mayor a derecha. Nódulos de 5mm en el segmento superior del LII (imagen 78). No se observan otros nódulos mayores de 4mm. Derrame pleural leve a derecha, sin signos de cavitación o engrosamiento pleural. Sin derrame pleural a izquierda. Pericardio sin alteraciones. Corazón de tamaño normal. Grandes vasos mediastínicos de trayecto y calibre normales. No se observan linfonodos mediastínicos aumentados de tamaño. Esqueleto torácico sin lesiones traumáticas ni infiltrativas evidentes.

IMPRESIÓN:
Foco de condensación asociado a cavitación del LSD. Enfisema leve centrolobulillar. Derrame pleural leve derecho